Hallazgos:
Examen técnicamente adecuado, con buena opacificación de la arteria pulmonar y sus ramas. Se observan defectos de llene en el árbol arterial pulmonar a nivel del segmento anterior del LSI, de los orígenes de las arterias para los segmentos basal posterior, basal medial y basal lateral del LID. Tronco de la arteria pulmonar de 25mm de diámetro. Cámaras cardiacas de tamaño conservado, con relación VD/VI < 1. Grandes vasos mediastínicos sin alteraciones. Con calcificaciones parietales a nivel aórtico. No se observan linfonodos mediastínicos aumentados de tamaño. Superficies pleurales y pericardio sin alteraciones. Árbol traqueo-bronquial principal permeable. Pulmones adecuadamente insuflados, atelectasias lineales bibasales y pequeños focos de condensación y areas de atenuación en vidrio esmerilado en los aspectos posteriores, inespecíficos.

Impresión:
Tromboembolismo pulmonar bilateral, sin signos de sobrecarga ventricular ni hipertensión pulmonar.